Tomografía computada de tórax

Hallazgos:
Pulmones poco insuflados. Árbol traqueo bronquial principal permeable. Opacidades bibasales de aspecto atelectásico-pasivas. Derrame pleural bilateral de leve cuantía. Adenopatías mediastínicas en región paratraqueal inferior derecha de 10 mm. Leve derrame pericárdico. Aorta como arteria pulmonar de calibre normal.

Impresión diagnóstica:
Derrame pleural bilateral de leve cuantía. Fenómenos atelectásicos bibasales. Adenopatías mediastínicas.